TOMOGRAFÍA COMPUTADA DE TÓRAX

HALLAZGOS:
Árbol tráqueo-bronquial principal permeable. Grandes vasos mediastínicos de trayecto y calibre normal. Pulmones bien insuflados, sin imágenes de condensación ni nódulos. No se observa derrame pleural. No se observa linfonodos mediastínicos aumentados de tamaño. Corazón de tamaño normal. Tres lesiones focales hepáticas hipodensas, la mayor de hasta 86 mm de diámetro mayor.

IMPRESIÓN DIAGNÓSTICA:
Lesiones hepáticas focales. Se sugiere estudio dirigido.